Hallazgos: Examen técnicamente adecuado, con buena opacificación de la aorta, arteria pulmonar y sus ramas. A la aorta de aorta ascendente, está en arco aórtico y aorta descendente, de trayecto calibre conservado, sin dilataciones patológicas ni en áreas de estenosis. Sin imágenes sugerentes de de flap de disección. No se observan defectos de llene en el árbol arterial pulmonar compatibles con trombos. Tronco de la arteria pulmonar de 25 mm de diámetro. Cámaras cardiacas de tamaño conservado, con relación VD/VI < 1. No se observan linfonodos mediastínicos aumentados de tamaño. Superficies pleurales y pericardio sin alteraciones. Árbol traquebronquial principal permeable. Pulmones adecuadamente insuflados, sin imágenes de condensación ni nódulos sospechosos. Esqueleto torácico sin lesiones.
Impresión diagnóstica: Examen sin hallazgos patológicos